TC de tórax

Hallazgos:
Árbol traqueobronquial principal permeable. No se observan focos de condensación. Persiste el nódulo pulmonar derecho sólido de 5 mm (imagen 131). Ha aparecido pequeña opacidad irregular centrolobulillar en segmento basal posterior del LII de 6 mm, que no presenta cambios al prono. Mínimo enfisema centrolobulillar, sin variaciones. Banda atelectásica subsegmentaria basal derecha. Superficies pleurales y pericardio sin alteraciones. Corazón de tamaño normal. Grandes vasos mediastínicos de trayecto y calibre normales. No se observan linfonodos mediastínicos aumentados de tamaño. Esqueleto torácico sin lesiones de aspecto infiltrativo. Reservorio de quimioterapia en región pectoral derecha con extremo del catéter en unión cavoatrial.

Impresión:
Aparición de pequeña opacidad centrolobulillar en el lóbulo inferior izquierdo. Estabilidad del nódulo pulmonar derecho. Resto del estudio sin variaciones significativas.